TC de tórax

Descripción de hallazgos:
Árbol tráqueo-bronquial principal permeable. Grandes vasos mediastínicos de trayecto y calibre normal. Pulmones poco insuflados, con extensos focos de condensación bilaterales que comprometen los segmentos posteriores de los lóbulos superiores y casi la totalidad de los lóbulos inferiores. Derrame pleural bilateral, algo mayor a derecha. No se observa linfonodos mediastínicos aumentados de tamaño. Corazón de tamaño normal. Tubo endotraqual con extremo distal a aproximadamente 2 cm de la carina. Vía venosa central yugular izquierda con extremo distal insinuado en vena cava superior. Sonda enteral con extremo distal infradiafragmático.

Impresión:
Focos de condensación bilaterales. Derrame pleural bilateral mayor a derecha.